Tomografía computada de tórax
Hallazgos: Artefacto de movimiento que disminuye calidad de la imagen. Aorta ascendente protésica. La zona de unión es levemente irregular, sin evidencia de dilataciones o pseudoaneurisma. El lumen de la prótesis permeable y de calibre normal. El nacimiento de las arterias coronarias es normal, sin evidencias de estenosis. Aneurisma de aorta descendente desde la región proximal, con trombosis parcial del lumen. Diámetro máximo en la región proximal de hasta 45 mm (reconstrucción en dos planos), sin cambios significativos al comparar con examen preoperatorio. Hacia distal la aorta se observa también dilatada, pero de menor calibre. Troncos supraaórticos de trayecto y calibre normales. Medidas de la aorta: Segmento Medida (mm) Anillo valvular aórtico 25 Porción sinusal 34 Unión sino-tubular 33 Aorta ascendente proximal 32 Aorta ascendente distal 30 Arco aórtico transverso 34 Arco aórtico distal 34 Aorta descendente 45 Descendente tercio medio 35 Descendente distal 30 Tronco de la arteria pulmonar de 17 mm de diámetro. Corazón de tamaño normal. Tráquea y bronquios principales permeables. No se observa imagen de condensación ni nódulos sospechosos Atelectasia subsegmentaria basal izquierda. Superficie pleural y pericárdico sin alteraciones. No se observa linfonodos mediastínicos mayores de 10 mm Esqueleto óseo sin lesiones traumáticas ni infiltrativas. Suturas metálicas esternales.
Impresión diagnóstica: Aneurisma aórtico. Reemplazo de aorta ascendente sin signos de complicación. Dilatación de aorta descendente parcialmente trombosado.